TC de tórax

Hallazgos:
Árbol tráqueo-bronquial principal permeable. Aorta de calibre normal. Placas de ateroma calcificadas en arco aórtico. Arteria subclavia derecha aberrante. Arteria pulmonar izquierda a nivel del tronco pulmonar mide 31 mm, asociada con aumento de tamaño del ventrículo derecho. Sonda nasogástrica bien posicionada. Pulmones bien insuflados, sin imágenes de condensación ni nódulos, con escasas áreas de mosaico de perfusión bilaterales. Leve derrame pleural bilateral, asociado con atelectasias pasivas. Banda atelectásica en segmento anteromedial del LII. No se observa linfonodos mediastínicos aumentados de tamaño. Corazón de tamaño aumentado. Enfisema de partes blandas, en pared torácica derecha. Cambios degenerativos de columna dorsal.

Impresión:
Leve derrame pleural bilateral, asociado con atelectasias pasivas. Signos de hipertensión pulmonar. Enfisema de partes blandas de pared torácica derecha.